Informe de TC de tórax

Antecedentes:
Shock multifactorial, hemorragia digestiva alta, isquemia mesentérica no obstructiva.

Hallazgos:
Vía aérea central permeable, con secreciones traqueales y en bronquio fuente izquierdo. Tubo traqueal a 29 mm de la carina. Atelectasia de gran parte de los lóbulos inferiores y del segmento posterior del lóbulo superior derecho. Pequeñas calcificaciones en la periferia del lóbulo inferior derecho atelectásico. Derrame pleural derecho moderado y leve a izquierda, sin signos de organización, con densidad de agua. Grandes vasos mediastínicos permeables y de calibre conservado. Corazón de tamaño normal. Calcificaciones en arterias coronarias. No se observa derrame pericárdico. Circulación colateral venosa periesofágica distal. Marcapasos en hemitórax anterior izquierdo, con extremos de electrodos en orejuela derecha y pared septal apical del VD. Sonda enteral avanzada a estómago. Signos de edema de la pared toracoabdominal. Catéter central derecho con extremo distal insinuado en aurícula derecha y catéter yugular izquierdo con extremo distal en vena cava superior. No se observa lesiones óseas traumáticas o destructivas.

Impresión:
Derrame pleural bilateral mayor a derecha. Atelectasia de lóbulos inferiores. Ateromatosis coronaria. Várices periesofágicas.